HALLAZGOS: Aorta torácica de calibre y trayecto conservados. No se observa flap de disección, hematomas ni ulceras penetrantes. Placas ateromatosas calcificadas aórticas, supra aórticas y de los vasos coronarios, donde impresiona observarse estenosis significativa en la coronaria derecha y descendente anterior. Tronco de la arteria pulmonar de 28 mm de diámetro. Corazón de tamaño normal. Pericardio sin alteraciones. Se observan algunos linfonodos mediastínicos menores a 10 mm. No se observa derrame pleural. Tráquea y bronquios principales permeables. No se observan focos de condensación ni nódulos pulmonares sospechosos. No se observan lesiones óseas infiltrativas ni destructivas. Incidentalmente se observa adelgazamientos focales del parénquima renal en forma bilateral, compatible con cicatrices renales. Leve hidronefrosis izquierda.
IMPRESIÓN DIAGNÓSTICA: Enfermedad ateromatosa aórtica, supra aórticas y coronaria.